Informe de TC de tórax

Descripción de hallazgos:
Árbol traqueo-bronquial principal permeable. No se observan focos de condensación ni nódulos pulmonares de carácter sospechoso. Pequeño nódulo de 3 mm en el segmento inferior de la língula (imagen 163) y otro 3 mm en el segmento basal posterior del lóbulo inferior izquierdo (imagen 199). Opacidad irregular retráctil con calcificaciones en el segmento superior de la língula, que determina una tenue retracción y dilatación bronquial. Tapón mucoso parcialmente calcificado hacia el segmento anterior del lóbulo superior derecho. Bandas atelectásicas subsegmentarias en ambas bases, predominantemente a derecha. Superficies pleurales y pericárdica sin alteraciones. Corazón de tamaño normal. Grandes vasos mediastínicos de calibre y trayecto normales, con algunas placas de ateroma calcificadas aórticas. Esqueleto torácico sin lesiones traumáticas ni infiltrativas evidentes. Fractura antigua del cuerpo del esternón. Hernia diafragmática posterior a derecha no complicada, con contenido adiposo.

Impresión:
Opacidad de aspecto cicatricial en la língula. Nódulos pulmonares de carácter inespecífico. Hernia diafragmática derecha. Ateromatosis aórtica.